Tomografía computada de tórax
Descripción de hallazgos: Tráquea y árbol bronquial principal permeables. No se observa imágenes sugerentes de condensación ni nódulos sospechosos. Nódulo de 3 mm en el segmento posterior del lóbulo superior derecho, sin cambios respecto a estudio previo. No se observa cambios en las pequeñas lesiones quísticas descritas previamente. Linfonodo intracisural izquierdo sin cambios. No se observa derrame pleural ni neumotórax. Corazón de tamaño normal, no se observa derrame pericárdico. Grandes vasos mediastínicos de calibre y trayecto normal. El tronco de la arteria pulmonar mide 24 mm. Ateromatosis calcificada del arco aórtico. Linfonodos mediastínicos de tamaño normal. Leve espondilosis dorsal, no se observa lesiones óseas agresivas.
Impresión diagnóstica: Control de pequeños quistes pulmonares, sin cambios. Ateromatosis calcificada del arco aórtico.